DESCRIPCIÓN DE HALLAZGOS: Vía aérea principal permeable. No se observa focos de condensación ni nódulos pulmonares mayores de 5 mm. No se identifica derrame pleural. Superficie pleural lisa. Grandes vasos del mediastino permeables y calibre conservado. Corazón de tamaño normal, sin derrame pericárdico. No se observa adenopatías mediastínicas, hiliares ni axilares. No se identifica lesiones óseas en destructivas.
IMPRESIÓN: Sin evidencia de diseminación secundaria.